TC DE TÓRAX
HALLAZGOS: Árbol tráqueo-bronquial principal permeable. opacidades en vidrio esmerilado bilaterales, algunas de morfología redondeada y predominio periférico. Superficies pleurales y pericardio sin alteraciones. No se observa derrame pleural. Corazón de tamaño normal. No se observa derrame pericárdico. Grandes vasos mediastínicos de trayecto y calibre normal.
IMPRESIÓN: Hallazgos altamente sugerentes de neumonía COVID-19.